Hallazgos:
Tráquea y bronquios de calibre normal, permeables. No se identifican imágenes sugerentes de lesión traqueal ni engrosamientos murales. No se observan imágenes de condensación ni nódulos pulmonares sospechosos. Granuloma calcificado de 2 mm lóbulo inferior derecho. Fina atelectasia subsegmentaria en lóbulo inferior izquierdo. Tubo de pleurostomía izquierdo en el plano cisural. Mínimo neumotórax laminar izquierdo. No se observa derrame pleural significativo. Pericardio sin alteraciones. Grandes vasos clínicos de calibre y trayecto conservados. Corazón de tamaño normal. No se identifican adenopatías mediastínicas ni axilares. No se observa neumomediastino ni colecciones. Moderado enfisema de las partes blandas de la pared torácica izquierda y en región cervical , de mayor cuantía en región retropectoral. Esqueleto torácico sin lesiones destructivas evidentes. Pequeño hematoma de 13 x 20mm en el espesor del músculo pectoral mayor izquierdo. Esófago con restos de contraste endoluminal, sin evidencia de extravasación.

Impresión:
Mínimo neumotórax izquierdo. Enfisema de las partes blandas la pared torácica izquierda y en región cervical baja.